INFORME DE TC DE TÓRAX

DESCRIPCIÓN DE HALLAZGOS:
Árbol traqueo-bronquial principal permeable. Cambios postquirúrgicos de lobectomía media. Engrosamiento nodular en relación a suturas asociada a algunas dilataciones bronquiales, que mide 25 x 11 mm, de menor tamaño. No se observa focos de condensación ni nódulos sospechosos. Superficies pleurales y pericardio sin alteraciones. Corazón de tamaño normal. Pericardio sin alteraciones. Grandes vasos mediastínicos de trayecto y calibre conservados. Algunas placas de ateromas cálcicas en aorta descendente. No se observan linfondodos mediastínicos aumentados de tamaño. Esqueleto torácico sin lesiones de aspecto agresivo. Calcificaciones mamarias bilaterales sin cambios.

IMPRESIÓN:
Sin evidencia de recidiva ni diseminación torácica.